Informe de TC de tórax
Hallazgos: Árbol tráqueo-bronquial principal permeable. Bronquiectasias cilíndricas de pared engrosada en ambos lóbulos inferiores, LM y língula. Pulmones bien insuflados con imágenes en árbol en brote ubicadas en el segmento basal posterior del LII, lingular inferior y medial del LM. Atelectasia subsegmentaria en el segmento medial del LM. Se observa mínimos focos de impactación mucosa en algunos bronquiolos. Grandes vasos mediastínicos de trayecto y calibre normal. Nódulo ubicado en el segmento ápico posterior, de 2 mm. No se observa derrame pleural. No se observa linfonodos mediastínicos aumentados de tamaño. Corazón de tamaño normal.
Impresión: Bronquiectasias multiples bilaterales. Imágenes en árbol en brote bilaterales, pudieran corresponder a bronquiolitis o impactación mucosa. Micronódulo pulmonar izquierdo, de naturaleza indeterminada.